TC de tórax

Descripción de hallazgos:
Árbol traqueo-bronquial principal permeable. Pulmones sin imágenes de condensación. Persiste opacidad nodular en vidrio esmerilado de 5 mm en el segmento apicoposterior del lóbulo superior izquierdo (imagen 105), el cual no muestra variaciones de tamaño. No han aparecido otros nódulos. Superficies pleurales y pericardio sin alteraciones. Corazón de tamaño normal. Grandes vasos mediastínicos de calibre y trayecto conservados. Escasas calcificaciones en territorio coronario izquierdo. No se observa linfonodos mediastínicos aumentados de tamaño. Esqueleto óseo torácico sin lesiones infiltrativas evidentes. Imágenes escleróticas en ambas escápulas y húmero izquierdo, con densidad mayor a 1000 UH, que posiblemente correspondan a focos de enostosis. Pequeños nódulos hipodensos tiroideos, con uno calcificado a izquierda.

Impresión:
Nódulo pulmonar izquierdo en vidrio esmerilado persistente, sin cambios. Ateromatosis coronaria. Nódulos tiroideos.